Tomografía computada de tórax
Descripción de hallazgos: Examen técnicamente adecuado, con buena opacificación de la arteria pulmonar y sus ramas. No se identifican defectos de llene del árbol arterial pulmonar, compatible con trombos. El tronco de la arteria pulmonar mide 24 mm de diámetro, y la relación VD/VI menor a 1, ambos valores normales. Grandes vasos mediastínicos de trayecto y calibre conservados. No se identifican linfonodos mediastínicos aumentados de tamaño. Corazón de tamaño en límite alto. Pericardio sin alteraciones. Árbol traqueo bronquial principal permeable. Opacidades lineales de aspecto cicatricial bicapicales. Opacidades en vidrio esmerilado, distribuidos en los segmentos posterior del lóbulo superior derecho, lóbulo medio y segmento lingular, con algunos nódulos periféricos con morfología de árbol en brote. No se identifican nódulos pulmonares mayores a 5 mm. Superficies pleurales sin alteraciones. Cambios degenerativos en las articulaciones costoesternales de las primeras costillas. Tiroides aumentada de volumen.
Impresión: Examen sin evidencia de tromboembolismo pulmonar. Focos en vidrio esmerilado de aspecto inflamatorio y bronquiolitis de preferencia en lóbulo medio y segmento lingular.